TC de tórax

ANTECEDENTES CLÍNICOS: Empiema tabicado. Sd. Febril. Se ha retirado el drenaje pleural derecho. Ha aumentado el derrame pleural derecho loculado, con múltiples burbujas de gas en su espesor. Las hojas pleurales se observan engrosadas y se enriquecen con el medio de contraste. Condensación y disminución de volumen del lóbulo inferior derecho sin variaciones. Leve aumento del derrame pleural izquierdo, sin signos de loculación y sin engrosamiento de las hojas pleurales y sin realce con el medio de contraste. Condensación periférica del lobulo inferior izquierdo, posiblemente por atelectasia pasiva secundaria al derrame. Linfonodos mediastínicos levemente aumentados de tamaño, sin variaciones. Ateromatosis aórtica. Cateter con su extremo distal en aurícula derecha